Hallazgos: Examen limitado por artefacto de movimiento respiratorio. Vía aérea principal permeable. Tubo traqueal a 37 mm de la carina. Derrame pleural bilateral moderado, con atelectasia de los segmentos basales posteriores y laterales de los lóbulos inferiores. No se observa nódulos pulmonares sospechosos. Grandes vasos mediastínicos de calibre conservado. Calcificaciones parietales aórticas. Corazón de tamaño normal. No se observa derrame pericárdico significativo. Linfonodos mediastínicos de tamaño normal. Sonda enteral avanzada a abdomen. Marcapasos en hemitórax izquierdo con electrodo con extremo distal en ventrículo derecho. Catéter yugular derecho con extremo distal en vena subclavia derecha. Algunas burbujas de gas de las partes blandas en la región cervical derecha. Acuñamiento de cuerpo vertebral dorsal T5.
Impresión: Derrame pleural bilateral moderado. Atelectasias bibasales. Ateromatosis aórtica.